HALLAZGOS:
Árbol tráqueo-bronquial principal permeable. Enfisema pulmonar centrolobulillar y paraseptal maypr en los lóbulos superiores. No se observan focos de condensación. Opacidad focal de morfología nosular con atenuación en virio esmerilado en el segmenro superior del LID, de 3.5 x 2.4 cm asociado a retracción de la cisura mayor. Tres opacidades nodulares derechas, dos en el segmento posterior del LSD de 8 y 9 mm y otra en el basal lateral derecho de 11 mm. A izquierda se observan dos nódulos con atenuación en vidrio esmerilado, el mayor de ellos de 7 mm. No se observa derrame pleural. Grandes vasos mediastínicos de trayecto y calibre normal. Aterosclerosis aórtica. No se observa linfonodos mediastínicos aumentados de tamaño. Corazón de tamaño normal. Osteopenia con patrón óseo moteado en forma difusa. Nódulo tiroideo izquierdo de 19 mm. Quiste renal derecho de 35 mm

IMPRESIÓN:
Opacidad focal en vidrio esmerilado en el segmento superior del lóbulo inferior derecho que puede corresponder a una lesión neoplásica. Se sugiere controlar en 1 mes. Nódulos pulmonares de naturaleza indeterminada. Patrón óseo moteado que se sugiere estudiar en forma dirigida. Enfisema pulmonar.